TC de tórax
Hallazgos: Árbol tráqueo bronquial principal permeable. No se observa imágenes de condensación ni nódulos mayores de 4 mm. Superficies pleurales y pericardio sin alteraciones. Corazón de tamaño normal. Grandes vasos mediastínicos de trayecto y calibre normales. No se observa linfonodos mediastínicos aumentados de tamaño. Nódulo hipodenso tiroideo en la unión del istmo con el lóbulo izquierdo, de 6 mm. Reservorio de quimioterapia en el plano celular subcutáneo de la región supraclavicular derecha, con catéter cuyo extremo distal se ubica en la vena cava superior. Imágenes escleróticas del cuarto arco costal derecho y húmero derecho, que se mantienen de similar tamaño y son sugerentes de un foco de enostosis.
Impresión: Control de Ca de colon, sin evidencias de diseminación intratorácica. Pequeña nódulo tiroideo izquierdo.